Tomografía computada de tórax
Hallazgos: Árbol tráqueo-bronquial principal permeable. Pulmones sin imágenes de condensación. Nódulos pulmonares de 3 y 4 mm en los segmentos superior del lóbulo inferior derecho y basal lateral del lóbulo inferior izquierdo, respectivamente, sin cambios. Nódulos en vidrio esmerilado de hasta 4 mm en el lóbulo inferior derecho y opacidad alargada en vidrio esmerilado en el segmento basal posterior del lóbulo inferior izquierdo, sin variaciones. No se observa derrame pleural. Grandes vasos mediastínicos de trayecto y calibre normal. No se observa linfonodos mediastínicos aumentados de tamaño. Corazón de tamaño normal. Aumento de tamaño tiroideo con nódulos hipodensos bilaterales de hasta 14 mm en su parénquima. Reservorio en pared torácica anterior izquierda con catéter con extremo en vena cava superior.
Impresión: Nódulos pulmonares bilaterales de aspecto indeterminado, sin cambios respecto a examen previo. Bocio multinodular.